Tomografía computada de tórax

Descripción de hallazgos:
Árbol traqueo-bronquial principal permeable. Pulmones adecuadamente insuflados, sin imágenes de condensación Nódulo pulmonar sólido de 3 mm en el segmento apical del lóbulo superior derecho (imagen 72, serie1), sin cambios. Pequeños nódulos pulmonares calcificados, benignos. Atelectasias subsegmentarias en língula. Superficies pleurales y pericardio sin alteraciones. Corazón de tamaño normal. Grandes vasos mediastínicos de trayecto y calibre normales. Ateromatosis calcificada aórtica y coronaria. No se observa linfonodos mediastínicos aumentados de tamaño. Espondilosis dorsal, resto del esqueleto torácico sin lesiones. Pequeñas hernias diafragmáticas posteriores con contenido adiposo.

Impresión:
Nódulo pulmonar en lóbulo superior derecho, de naturaleza indeterminada, sin cambios. Ateromatosis aórtica y coronaria.